Tomografía computada de tórax

Hallazgos:
Aorta torácica permeable, de calibre conservado. No se observa defectos de llene, ni signos de disección. No hay engrosamientos parietales. Vasos supraaórticos permeables, de calibre conservado y configuración habitual. Arteria pulmonar con adecuada del tronco y las ramas de sus ramas. No se observan defectos de llene sugerentes de trombos. Calibre del tronco de la arteria pulmonar alcanza 2,3 cm, en la bifuracion. La relación entre el diámetro del ventrículo derecho y el ventrículo izquierdo es menor a 1. No se observa derrame pericárdico ni derrame pleural. A nivel del parénquima pulmonar no observo focos de condensación. En el segmento basal lateral del lóbulo inferior derecho se observa un nódulo redondo, de bordes netos, de 5mm. nódulo de 3 mm en segmento apicoposterior del lóbulo superior izquierdo. El calibre de las arterias bronquiales se encuentra dentro de lo normal. Hígado, bazo, páncreas, suprarrenales y porción visible de asas de intestino, son de características tomográficas conservadas.

Impresión:
Estudio angiográfico por tomografia computada sin hallazgos patologicos. Dos pequeños nodulos pulmonares, de naturaleza indeterminada.